TC de tórax
Descripción de hallazgos: Tráquea y bronquios principales permeables. Aorta y vasos supraaórticos de trayecto y calibre normales. Abundantes placas ateromatosas calcificadas en el arco aórtico y aorta descendente. Escasas placas calcificadas en aorta ascendente. Tronco y arteria pulmonar de calibre normal. Linonodos mediastínicos paratraqueales y subcarinales aumentados de tamaño. Los paratraqueales de 11 a 12 mm, los subcarinales de 19 mm. Linfonodo paraesofágico de 12 mm de diámetro. Corazón de tamaño dentro de rangos normales. Calcificaciones en territorio de arterias coronarias. Derrame pleural bilateral de leve moderada cuantía. Fenómenos de atelectasia pasiva en los lóbulos inferiores, adyacente al derrame pleural. Escasos septos interlobulillares engrosados en las bases pulmonares posiblemente por congestión pulmonar.
Impresión: Ateromatosis aorta coronaria. Derrame pleural bilateral y signos sugerentes de edema intersticial en las bases pulmonares. Linfonodos mediastínicos aumentados de tamaño.